Informe de TC de tórax

Descripción de hallazgos:
Vía aérea principal tráquea y bronquios principales permeables. Pulmones adecuadamente insuflados, no se identifican focos de condensación. Tres nódulos sólidos de hasta 6 mm en segmento lingular. Moderado a severo derrame pleural derecho con densidad líquida, sin identificar tabiques ni tampoco engrosamiento pleural. Atelectasia lobar inferior derecha y subsegmentarias basales izquierdas. Corazón de tamaño normal. Superficie pericárdica sin alteraciones. Tronco de la arteria pulmonar mide 28 mm. Aorta ascendente con placas ateromatosas calcificadas marginales a nivel del cayado. No se identifican adenopatías mediastínicas. En cortes abdominales se evidencian hígado disminuido de tamaño, con contornos nodulares y densidad conservadas. Presenta discreta cantidad de ascitis perihepática. Cuerpos vertebrales de morfología conservada con signos de osteopenia. Se aprecian dos pequeñas zonas numulares de aspecto lítico, bien definidas, con densidad de partes blandas en el arco costal posterior de la cuarta costilla derecha.

Impresión diagnóstica:
Moderado a severo derrame pleural derecho. Atelectasia lobar derecha y subsegmentaria a izquierda. Signos de daño hepático crónico asociado a ascitis perihepática. .